Informe de TC de tórax
Descripción de hallazgos: Examen con buena opacificación de la arteria pulmonar y sus ramas. No se observan defectos de llene en el árbol arterial pulmonar compatibles con trombos. Tronco de la arteria pulmonar de 31 mm de diámetro con una relación Ao/AP menor a 1. Aorta ascendente mide hasta 44 mm de diámetro mayor Cámaras cardiacas de tamaño conservado, con relación VD/VI < 1. Moderada ateromatosis cálcica de la aorta y vasos supraaórticos. Calcificaciones coronarias. No se observan linfonodos mediastínicos ni hiliares mayores a 10 mm. Herniación a través del hiato diafragmático de contenido adiposo abdominal hacia el mediastino posterior. Superficies pleurales y pericardio sin alteraciones. Árbol traqueo-bronquial principal permeable con engrosamiento bronquial difuso. Pulmones poco insuflados, con artefactos de movimiento que limitan su interpretación. Focos de condensación y opacidades nodulares mal definidas ubicados en el segmento posterior del lóbulo superior derecho y otro de menor tamaño en el segmento lingular inferior. También se observan pequeños focos de relleno alveolar en segmentos posteriores de ambos lóbulos inferiores. Patrón de atenuación en mosaico, con menor representación de la vasculatura pulmonar en las áreas de menor densidad. Moderado a severo enfisema centroacinar y paraseptal en ambos campos pulmonares. Esqueleto torácico sin lesiones destructivas evidentes. Cambios degenerativos segmentarios en columna . Imagen hiperdensa en arco posterior de la quinta costilla izquierda (mayor a 1500 UH) con el aspecto de un foco de enostosis.
Impresión: Examen sin evidencias de tromboembolismo pulmonar. Focos de condensación, imágenes de relleno alveolar y opacidades nodulares mal definidas de aspecto inflamatorio - Infeccioso. Moderado a severo enfisema pulmonar y patrón de atenuación mosaico, posiblemente por patología de la vía aérea pequeña. Ateromatosis aortocoronaria y de vasos supraaórticos. Dilatación de la aorta ascendente y del tronco la arteria pulmonar.